HALLAZGOS:
Árbol traqueo-bronquial principal permeable. No se identifica imágenes de condensación. Estabilidad en los nódulos en vidrio esmerilado en el segmento apicoposterior del lóbulo superior izquierdo de 4 y 6 mm (imagen 96 y 95) y del segmento superior del lóbulo inferior izquierdo de 7 mm (imagen 136). Pequeños nódulos sólidos pulmonares bilaterales de hasta 4 mm, sin cambios significativos. Superficies pleurales y pericardio sin alteraciones. Corazón de tamaño normal. Placas ateromatosas calcificadas en la aorta torácica y en el origen de los vasos supraaórticos. No se observa linfonodos mediastínicos aumentados de tamaño. Esqueleto torácico sin lesiones traumáticas ni infiltrativas evidentes. Hernia hiatal por deslizamiento, sin cambios. Calcificación puntiforme en la región pectoral izquierda. Quistes parapiélicos renales izquierdos.

IMPRESIÓN:
Estabilidad de los pequeños nódulos pulmonares sólidos y subsólidos que se controlan. Ateromatosis cálcica aortica y de los vasos supraaórticos. Hernia hiatal por deslizamiento.